TC de tórax

Antecedentes clínicos:
Ileo postoperatorio. Obs neumonía izquierda. Shock séptico.

Hallazgos:
Tubo traqueal bien situado. Artefactos de movimiento bilaterales que limitan parcialmente la evolución. Leve derrame pleural marginal bilateral y atelectasia en los lóbulos inferiores asociado al derrame. Banda atelectásica basal derecha, Quistes enfisematosos bilaterales. No se observan focos de condensación. Aorta torácica de trayecto y calibre conservado. Tronco de la arteria pulmonar de calibre normal, mide 27 mm. Corazón aumentado tamaño a expensas del VI. No se observan linfonodos hiliares o mediastínicos aumentados de tamaño. Lóbulo tiroideo izquierdo aumentado de tamaño, de estructura heterogénea y con imágenes nodulares en su espesor. No se observan adenopatías cervicales inferiores o axilares. No se identifican lesiones óseas.

Impresión:
Leve derrame pleural bilateral y atelectasia leve en los lóbulos inferiores. Enfisema pulmonar. Cardiomegalia. Bocio nodular.